INFORME DE TC DE TÓRAX

HALLAZGOS:
Árbol tráqueo-bronquial principal permeable, con secreciones en tráquea y bronquios fuentes. Bronquiectasias cilíndricas bilaterales, de predominio derecho, asociadas a engrosamiento difuso de las paredes bronquiales y fenómenos de impactación mucosa en la vía aérea distal. Sin imágenes de condensación. Densidades nodulares centrolobulillares bilaterales, mayores a derecha, con mayor compromiso del lóbulo superior, algunas con disposición en "árbol en brote". Atelectasias subsegmentarias basales derechas y atelectasia parcial del lóbulo inferior izquierdo. Superficies pleurales y pericardio sin alteraciones, no se observa derrame. Corazón de tamaño normal. Grandes vasos mediastínicos de trayecto y calibre normales. Calcificaciones parietales en el arco aórtico y en aorta descendente. Linfonodos mediastínicos de hasta 10 mm. Sonda enteral con extremo distal avanzado a abdomen, sin acodaduras en su trayecto torácico. Incurvación escoliótica de convexidad derecha de columna dorsal, espondilosis y leve acuñamiento de cuerpos vertebrales dorsales medios. Lesiones líticas en ambas glenoides y cabeza humeral derecha, de aspecto degenerativo. Pequeño hemangioma de 13 mm en el cuerpo vertebral T10.

IMPRESIÓN DIAGNÓSTICA:
Examen sin evidencias de diseminación torácica. Bronquiectasias bilaterales y signos de bronquiolitis infecciosa. Atelectasias bibasales. Ateromatosis aórtica.